TC de tórax
Antecedentes: Cáncer de íleon en seguimiento, control. Se cuenta con tomografía de agosto de 2018 para comparar.
Descripción de hallazgos: Vía aérea principal permeable. No se observa focos de condensación ni nódulos sospechosos. Bandas parenquimatosas de aspecto residual en el lóbulo superior derecho y lóbulos inferiores. No se observa derrame pleural. Grandes vasos mediastínicos de calibre normal y permeables. Corazón de tamaño normal. No se observa derrame pericárdico. Calcificaciones en arterias coronarias. Nódulos hipodensos tiroideos bilaterales. No se observa adenopatías. No se observa lesiones óseas destructivas. Reservorio de quimioterapia subcutáneo pectoral derecho con extremo distal de catéter en vena subclavia derecha.
Impresión: Sin evidencias de diseminación secundaria. Ateromatosis coronaria. Nódulos tiroideos bilaterales.